Tomografía computada de tórax

Hallazgos:
En el parénquima pulmonar no han aparecido nódulos ni signos de compromiso intersticial. Bandas lineales de aspecto hijpoventilatorio basal. Grandes vasos de configuración y calibre normal. Ateromatosis aórtica. Corazón levemente aumentado de tamaño. Hernia hiatal por deslizamiento.

Impresión:
Examen sin evidencias de diseminación secundaria intratorácica.